Descripción de hallazgos: Árbol tráqueo-bronquial principal permeable. Se observa compromiso obstructivo distal al bronquio del lóbulo inferior izquierdo y sus ramas en relación a atelectasia lobar. Grandes vasos mediastínicos de trayecto y calibre normal. Ateromatosis aórtica especialmente en trayecto ascendente y cayado. Ateromatosis de arteria coronaria izquierda. Pulmón derecho bien insuflado. Pulmón izquierdo con importante disminución de volumen. Se observa atelectasia y condensación en el LII con mayor compromiso de los segmentos basales, hipodenso en los cortes con uso de contraste, de contorno parcialmente definido algo nodular. Derrame pleural izquierdo loculado, especialmente hacia la región lateral y superior, con densidad en rango líquido, homogénea. Que se asocia a engrosamiento irregular y nódulos pleurales d distintos tamaños y formas, que se distribuyen en forma concéntrica. Además se observa engrosamiento nodular de la cisura mayor izquierda. No se observan linfonodos mediastínicos aumentados de tamaño en rango patológico. Corazón de tamaño normal. Pericardio sin alteraciones. Ateromatosis del tronco celiaco y arteria mesentérica superior.
Impresión: Derrame pleural izquierdo tabicado, de aspecto neoplásico. Atelectasia y condensación en el LII con un área hipodensa en su espesor que puede corresponder a una lesión neoplásica, y eventualmente un foco infeccioso. Ateromatosis aórtica y de las arterias coronarias.